TC de tórax
Hallazgos: Traquea y bronquios permeables. Condensación en el lóbulo inferior derecho que compromete el segmento basal posterior y lateral. Bandas atelectásicas basales izquierda. Tenue aumento de densidad en vidrio esmerilado en la región basal posterior derecha a la altura del seno costofrénico. Discreto derrame pleural derecho. Grandes vasos de configuración y calibre conservado. Corazón de tamaño normal. No se observan linfonodos aumentados de tamaño. Vía venosa con extremo en aurícula derecha.
Impresión: Condensación basal posterior derecha compatible con contusión pulmonar. Bandas atelectásicas basales izquierdas.